TC de tórax

Hallazgos:
Aorta torácica de calibre y trayecto conservados en todos sus segmentos Medidas de la aorta: Segmento Medida (mm) Anillo valvular aórtico 26 X 27 Porción sinusal 37 X 36 X 36 Unión sino-tubular 25 Aorta ascendente proximal 23 Aorta ascendente distal 23 Arco aórtico transverso 20 Arco aórtico distal 19 Istmo 17 Aorta descendente 18 No hay evidencia de hematoma mural ni disección de la aorta torácica. Arterias coronarias de origen convencional, permeables, con dominancia coronaria derecha. Tronco de la arteria pulmonar de 24 mm de diámetro, permeable al igual que las ramas intrapulmonares, sin evidencia de tromboembolismo. Corazón de tamaño normal. Linfonodos mediastínicos de tamaño normal. Superficies pleurales y pericardio sin alteraciones. Árbol traqueo-bronquial principal permeable. Pulmones adecuadamente insuflados, sin imágenes de condensación ni nódulos. Esqueleto torácico sin lesiones. Dilatación del segmento distal del esófago torácico.

Impresión diagnóstica:
Examen negativo para síndrome aórtico agudo. Dilatación del esófago torácico lo que puede reflejar un trastorno motor.